TC de tórax

Hallazgos:
Árbol traqueo-bronquial principal permeable. Pequeñas imágenes nodulares endoluminales de tráquea superior y en bronquio segmentario lingular, sugerente de secreciones. Lesión pulmonar quística en el segmento superior del LID de contenido aéreo, de 20 x 25 x 31 mm en sus ejes axiales y cefalocaudal respectivamente, presenta engrosamiento con densidad partes blandas de su pared, de espesor irregular, el que alcanza hasta 5 mm. Nódulos sólidos adyacentes de hasta 6 mm, uno en relación a la pleura. Nódulo sólido de 4 mm en el segmento lateral del LM (imagen 215). Nódulo subpleural de 4 mm en el segmento superior del LII, con características de linfonodo típico. Opacidad nodular en vidrio esmerilado de 17 x 10 mm en el segmento superior del LII, adyacente a un área de enfisema. Enfisema paraseptal y centrolobulillar moderado. Corazón de tamaño normal. Calcificaciones del anillo valvular aórtico. Grandes vasos mediastínicos de trayecto y calibre normales. Ateromatosis aortocoronaria. Adenopatía hiliar derecha de 9 mm. Nódulo sólido en el mediastino prevascular de 15 mm, ovalado y de bordes bien definidos. Espondilosis dorsal. No se observa lesiones traumáticas ni infiltrativas evidentes.

Impresión:
Lesión pulmonar quística de pared engrosada, sospechosa de neoplasia en el lóbulo inferior derecho, pequeños nódulos satélites adyacentes. Adenopatía hiliar derecha. Nódulo en el mediastino prevascular de aspecto no agresivo, sugerente de timoma o quiste tímico. Enfisema pulmonar moderado. Ateromatosis aortocoronaria.